TC de tórax

Hallazgos:
Examen limitado por artefactos de movimiento lo que impide una adecuada visualización de ramas subsegmentarias. Se obtiene una adecuada opacificación de la arteria pulmonar y sus ramas, se observan imágenes endoluminales sugerentes de trombos en la rama pulmonar izquierda a nivel de la bifurcación que se extiende a la rama del lóbulo superior y segmento ápico-posterior, rama descendente interlobar con compromiso de la língula y segmento basal anteromedial y lateral del lóbulo inferior. No hay signos evidentes de tromboembolismo a derecha. Tronco de arteria pulmonar aumentado de calibre (3,1 cm) Árbol tráqueo-bronquial principal permeable. Grandes vasos mediastínicos de trayecto y calibre normal. Atelectasia del lóbulo superior derecho, con hiperinsuflación compensatoria del segmento superior del lóbulo inferior derecho. Imágenes de relleno centrolobulillar del lóbulo inferior derecho que impresionan secundarios a fenómenos de hipoventilación o proceso infeccioso. Leve derrame pleural bilateral, mayor a derecha. No se observa linfonodos mediastínicos aumentados de tamaño. Aumento de volumen de cavidades cardíacas derechas. No se observa derrame pericárdico. Ascenso del hemidiafragma derecho.

Impresión diagnóstica:
Tromboembolismo pulmonar con compromiso de la arteria pulmonar izquierda con extensión según lo descrito.Signos de hipertensión pulmonar y sobrecarga ventricular derecha. Atelectasia del lóbulo superior derecho. Leve derrame pleural bilateral.